Descripción de hallazgos: Árbol tráqueo-bronquial principal permeable. Grandes vasos mediastínicos de trayecto y calibre normal. Calcificaciones parietales a nivel del tronco arterial braquiocefálico derecho, arco aórtico y en la aorta descendente. Pulmones bien insuflados, sin imágenes de condensación. En la periferia pulmonar, y de preferencia en las bases pulmonares, se observan imágenes en vidrio esmerilado y un tenue patrón reticular asociado a bronquiectasias. Nódulo paracisural en el lóbulo inferior izquierdo de 7mm, probablemente corresponda a linfonodo. No se observa derrame pleural. No se observa linfonodos mediastínicos aumentados de tamaño. Corazón de tamaño normal. Calcificaciones parietales de la arteria coronaria derecha y circunfleja.
Impresión: Signos de enfermedad pulmonar intersticial con elementos de fibrosis. Calcificaciones parietales del arco aórtico, aorta descendente, tronco braquiocefálico derecho, coronaria derecha y circunfleja.